TC de tórax

Hallazgos:
Árbol traqueobronquial principal permeable. Engrosamiento de las paredes bronquiales. Disminución de volumen del pulmón derecho. Bronquiectasias cilíndricas en lóbulos medio e inferior derecho, asociadas a atelectasia completa de ambos lóbulos. Nódulo calcificado de 7 mm en el segmento apical del lóbulo superior derecho asociado a bandas parenquimatosas irregulares y micronódulos. No se observan imágenes de condensación. Atelectasias subsegmentarias en el segmento anterior del LSD. Superficies pleurales y pericardio sin alteraciones. Principales vasos mediastínicos de calibre y trayecto normales. No se observan linfonodos mediastínicos aumentados de tamaño. Algunos calcificados paratraqueales superiores e hiliares izquierdos, de tamaño normal. Esqueleto toráxico sin lesiones traumáticas ni infiltrativas evidentes.

Impresión:
Bronquiectasias y atelectasia completa del lóbulo medio e inferior derecho, probablemente cicatricial. Los cambios descritos en el lóbulo superior derecho pueden ser de origen secuelar.